TC de tórax

Descripción de hallazgos:
Vía aérea central permeable. Enfisema pulmonar leve. Opacidades lineales y en banda de predominio en campo pulmonar izquierdo, de aspecto residual y que no han variado. Engrosamiento de los septos interlobulillares y algunos nódulos subpleurales a derecha, sin variación. Derrame pleural derecho laminar, organizado, estable. Corazón y vasos mediastínicos de calibre conservado, nódulo mediastínico con densidad de partes blandas prevascular de aproximadamente 15 mm (imagen 92), sin cambios. No hay derrame pericárdico. Pequeñas lesiones óseas mixtas, de predominio de los cuerpos vertebrales, que no presenta cambios significativos.

Impresión:
Control de neoplasia diseminada, persiste el engrosamiento nodular subpleural, y leve derrame pleural derecho sin variación. Persiste nódulo mediastínico sin cambios. Persisten pequeñas lesiones óseas, sin variación significativa.